Informe de TC de tórax
Hallazgos: Adecuada opacificación de arterias pulmonares. No se identifican defectos intraluminales sugerentes de tromboembolismo pulmonar. Árbol tráqueo-bronquial principal permeable. Pulmones bien insuflados, sin sombras de condensación ni nódulos. No se observa derrame pleural. No se observa linfonodos mediastínicos aumentados de tamaño. Grandes vasos mediastínicos de trayecto y calibre normal. Tronco de arteria pulmonar aumentado de calibre, hasta 30mm Corazón con aumento de amplitud del ventrículo derecho, con relación VD/VI mayor a 1. Fracturas de arcos anteriores de costillas 7, 8 y 8 a izquierda.
Impresión: Examen negativo para de TEP actual Fracturas costales izquierdas Algunos signos de hipertensión pulmonar y sobre carga ventricular derecha.